TC de tórax
Hallazgos: Árbol traqueo-bronquial principal permeable. Pulmones hipoinsuflados. Disminución significativa de las opacidades pulmonares en vidrio esmerilado y focos de condensación en lóbulo superior derecho e izquierdo y lóbulo medio. Se ha confinado una opacidad nodular en el lóbulo superior derecho de aproximadamente 24 mm que retrae discretamente la pleura adyacente. Persiste el engrosamiento del intersticio axial y periférico. Cambios post pleurodesis izquierdas, sin cambios significativos. Derrame pleural bilateral de mayor cuantía a derecha. Calcificaciones izquierdas sin variaciones significativas. Persiste derrame pericárdico, de leve mayor cuantía que el examen previo. Corazón aumentado de tamaño. Linfonodos mediastínicos e hiliares derechos persisten aumentados de tamaño, de hasta 19 mm a nivel del hilio derecho. Grandes vasos mediastínicos sin alteraciones. Esqueleto torácico sin lesiones traumáticas ni infiltrativas evidentes. Catéter venoso central con extremo distal en vena cava superior.
Impresión: Disminución en extensión del compromiso inflamatorio-infeccioso pulmonar según lo descrito. Moderado derrame pleural a derecha y leve a izquierda. Leve derrame pericárdico. Opacidad nodular focal en el lóbulo superior derecho. Se sugiere controlar. Resto del estudio sin cambios significativos.